Hallazgos:
Árbol traqueo-bronquial principal permeable. Pulmones adecuadamente insuflados, sin imágenes de condensación ni nódulos. Aislada opacidad en vidrio esmerilado lingular de 8 mm. Superficies pleurales y pericardio sin alteraciones. Corazón de tamaño normal. Grandes vasos mediastínicos de trayecto y calibre normales. Ateromatosis aórtica. No se observan linfonodos mediastínicos aumentados de tamaño. Esqueleto torácico sin lesiones de aspecto agresivo. Nódulo hipodenso tiroideo derecho de 24 mm de diámetro mayor.

Impresión:
Aislada opacidad lingular de pequeño tamaño que puede ser por compromiso secundario de COVID 19. Ateromatosis aórtica. Nódulo tiroideo derecho.